Informe de TC de tórax
Hallazgos: Tráquea y bronquios fuentes permeables. Bronquiectasias quísticas y atelectasia completa del LSI. No se observa focos de condensación. Tenues opacidades centrolobulillares mal definidas y vidrio esmerilado bilaterales de distribución difusa y predominio en lóbulos superiores. Bronquiolectasias y opacidad lineal periférica del segmento medial del LM, de aspecto cicatricial. Opacidad nodular focal de aproximadamente 14 mm en el segmento posterior de LSD (imagen 67). Mínimo enfisema centrolobulillar. Pequeñas densidades nodulares menores de 4 mm bilaterales. Bandas parenquimatosas de los lóbulos inferiores de aspecto cicatricial. No se observa derrame pleural. Grandes vasos mediastínicos permeables y de calibre conservado. Calcificaciones parietales aórticas. Corazón de tamaño normal. Linfonodos mediastínicos de tamaño normal. Esqueleto torácico sin lesiones destructivas.
Impresión diagnóstica: Opacidad nodular focal en el LSD de naturaleza indeterminada. Se sugiere controlar en 3 meses. Atelectasia cicatricial del LSI, considerar secuelas de TBC. Vidrio esmerilado bilateral, inespecífico, pudiera ser de origen inflamatorio. Ateromatosis aórtica.